Tomografía computada de tórax

Hallazgos:
Tráquea y bronquios principales permeables. Disminución del calibre de los bronquios segmentarios del lóbulo inferior izquierdo por compresión extrínseca. No observo focos de condensación. Engrosamiento pleural izquierdo circunferencial y multinodular de aspecto neoplásico, con nódulos de hasta 58 mm, que presentan realce heterogéneo tras la administración del contraste, que impresiona infiltrar el pericardio, diafragma adyacente y parcialmente en la pared torácica en el tejido adiposo extrapleural. Leve derrame pleural izquierdo. Múltiples nódulos sólidos bilaterales, el mayor de ellos ubicado en el segmento basal posterior del LID de 23 mm de diámetro mayor (imagen 225). Corazón de tamaño normal. No observo derrame pericárdico. Grandes vasos mediastínicos de calibre y trayecto conservados. Placas de ateroma calcificadas aórticas. Masa paratraqueal superior derecha de 31 mm de diámetro. Adenopatías mediastínicas paratraqueales superiores derechas y prevasculares de hasta 14 mm. Adenopatías supraclaviculares derechas de hasta 13 mm. Esqueleto torácico sin lesiones infiltrativas evidentes.

Impresión:
Engrosamiento pleural izquierdo de aspecto neoplásico que impresiona invadir pericardio, pared torácica y diafragma adyacente, asociado a múltiples nódulos pulmonares y adenopatías mediastínicas y supraclaviculares de aspecto metastásico.